Informe de TC de tórax

Hallazgos:
Árbol traqueo-bronquial principal permeable. Dilatación del bronquio segmentario anterior del lóbulo superior derecho. No se observa imágenes de condensación ni nódulos pulmonares. Opacidades reticulares periféricas de predominio en lóbulos superiores asociadas a escaso vidrio esmerilado, aisladas bronquiectasias por tracción ni panal. Superficies pleurales y pericardio sin alteraciones. Corazón de tamaño normal. Grandes vasos mediastínicos de calibre conservado. Pequeñas placas calcificadas en origen de arteria subclavia izquierda y en aorta descendente proximal, no significativas. No se observa adenopatías mediastínicas, hiliares ni axilares. Esqueleto torácico sin lesiones traumáticas ni infiltrativas evidentes. Espondilosis de columna dorsal baja.

Impresión:
Enfermedad pulmonar difusa con patrón indeterminado para neumonía intersticial usual. Ateromatosis aórtica.